Informe de TC de tórax

Descripción de hallazgos:
Arbol traqueobronquial principal permeable. Grandes vasos mediastínicos de trayecto normal. La arteria pulmonar mide 31 mm en su eje mayor. Pulmones regularmente insuflados con pequeño foco de condensación basal izquierdo, probablemente atelectásico asociado a leve derrame ipsilateral. Bandas atelectásicas basales posteriores. Nódulo pulmonar de 5 mm en el segmento apical del lóbulo superior derecho. Nódulo de 4 mm en el segmento anterior del lóbulo superior derecho. Se observan adenopatías retrocrurales, la mayor de ellas mide 17 mm en su eje mayor ubicada a izquierda. No se observan otros linfonodos mediastínicos aumentados de tamaño. No se observa neumotórax. Corazón de tamaño normal. No se observa derrame pericárdico. Espondilosis multisegmentaria con fracturas de cuerpos vertebrales T12 y T9 y algunas lesiones líticas y escleróticas en la columna y las costillas.

Impresión:
Adenopatías retrocrurales. Nódulos pulmonares de características indeterminadas. Aplastamiento parcial de cuerpos vertebrales T12 y T9 y lesiones óseas sospechosas de implantes secundarios. Dilatación de la arteria pulmonar. Leve dilatación de aorta ascendente.